Hallazgos: Comparando con estudio anterior, se observa progresión del compromiso pulmonar derecho, caracterizado por mayor engrosamiento peribronquial y septal difuso de aspecto nodular, asociado a áreas segmentarias de vidrio esmerilado y aparición de un foco de condensación paracisural. Los nódulos descritos en el lóbulo superior se mantienen de igual tamaño. Han aparecido dos nuevos nódulos de ubicación perilinfática, el mayor de 7 mm ubicado en el segmento anterior del lóbulo superior derecho. También ha aparecido leve derrame pleural laminar derecho. Corazón de tamaño normal, con leve derrame pericárdico, sin cambios. Grandes vasos mediastínicos de calibre normal. La arteria pulmonar mide 27 mm y no hay evidencias de imágenes sugerentes de trombos en este no angiográfico. No se observa adenopatías mediastínicas, hiliares ni parietales. Estructura ósea sin alteraciones.
Impresión: Control de Ca pulmonar, con signos de progresión de la linfagitis carcinomatosa derecha. Mínimo derrame pleural derecho. Leve derrame pericárdico, sin cambios.